TC de tórax

Descripción de hallazgos:
Se logra adecuada opacificación de la arteria pulmonar, la que es de calibre normal, a nivel de su tronco principal. No se identifica defectos de llene endoluminales sugerentes de trombos. Grandes vasos mediastínicos de configuración habitual. Algunos linfonodos mediastínicos de tamaño dentro de límites normales. Linfonodos calcificados en el hilio pulmonar izquierdo. Árbol traqueo bronquial principal de calibre normal y permeable. Pulmones moderadamente insuflados. Banda atelectásica basal izquierda. No se observan focos de condensación pulmonar. No hay signos de derrame pleural ni neumotórax. Corazón de tamaño normal sin signos de derrame pericárdico. Aorta de calibre normal con algunas placas ateromatosas calcificadas en el arco.

Impresión diagnóstica:
Examen negativo para tromboembolismo pulmonar.